Hallazgos:
Aorta torácica tortuosa, con dilatación aneurismática fusiforme de hasta 66 mm de diámetro. Se observa extenso trombo mural hipodenso en semiluna que, al nivel del origen de la vena pulmonar inferior derecha, condiciona una estenosis luminaL del 40%. No se observa flap de disección ni hiperdensidad parietal aórtica. Algunas placas de ateroma calcificadas parietales en la aorta ascendente, arco aórtico, aorta descendete y arterias coronarias. La aorta ascendente mide 41 mm y el tronco de la arteria pulmonar 29 mm. No se observan defectos de llene en el árbol arterial pulmonar compatibles con trombos. Árbol traqueo bronquial principal permeable. No se observan imágenes de condensación derrame pleural ni neumotórax. No se observan linfonodos mediastínicos aumentados de tamaño. Corazón aumentado de tamaño. No se observa derrame pericárdico. Lesión nodular sólida suprarrenal izquierda de 21 mm de diámetro y 2UH de atenuación, compatible con adenoma suprarrenal.

Impresión diagnóstica:
Aneurisma aórtico fusiforme parcialmente trombosado, sin signos de complicación actual. Dilatación de la aorta ascendente. Cardiomegalia. Adenoma suprarrenal izquierdo.